Hallazgos: Vía aérea principal permeable, engrosada en forma difusa. Moderado enfisema pulmonar paraseptal y centrolobulillar. En relación a una lesión quística lobulada del segmento basal posterior del lóbulo inferior derecho de aproximadamente 30 mm, que ha aumentado de tamaño, destaca la aparición de un engrosamiento parietal nodular sólido de aproximadamente 14 x 19 mm, que se acompaña de distorsión de la arquitectura del parénquima adyacente (imagen 210). También se ha hecho evidente una lesión nodular de márgenes espiculados, con broncograma aéreo, subpleural de aproximadamente 22 mm en su eje mayor en el plano axial en el segmento basal posterior del lóbulo inferior izquierdo (imagen 182). Pequeños nódulos periféricos en lóbulos superiores, posiblemente por bronquiolitis respiratoria en relación con hábito tabáquico. No se identifica derrame pleural. Superficie pleural lisa. Grandes vasos mediastínicos de calibre conservado. Calcificaciones parietales aórticas. Corazón de tamaño normal, sin derrame pericárdico. Calcificaciones coronarias. No se observa adenopatías según criterio de tamaño. Algunos linfonodos calcificados. Hernia diafragmática posterior derecha con contenido adiposo. No se identifica lesiones óseas destructivas.
Impresión diagnóstica: Opacidades pulmonares focales en lóbulos inferiores, de aspecto neoplásico. Moderado enfisema pulmonar. Ateromatosis aortocoronaria.